TOMOGRAFÍA COMPUTADA DE TÓRAX
DESCRIPCIÓN DE HALLAZGOS: Examen técnicamente adecuado, con buena opacificación de la arteria pulmonar y sus ramas. No se observan defectos de llene en la arteria pulmonar, sus ramas lobares y segmentarias. Tronco de la arteria pulmonar de 25 mm de diámetro. Cámaras cardiacas de tamaño conservado, con relación VD/VI menor a 1. Grandes vasos mediastínicos sin alteraciones. No se observan linfonodos mediastínicos aumentados de tamaño. Leve derrame pleural y leve neumotórax a derecha. No se observa derrame pleural ni neumotórax a izquierda ni derrame pericárdico. Árbol traqueo-bronquial principal permeable. Cambios postquirúrgicos en la pared torácica lateral con resección parcial del segundo y tercer arco costal derecho, extenso enfisema de partes blandas y resección parcial del lóbulo superior derecho con sutura metálica asociada a opacidad por hemorragia del parénquima adyacente. No se observan otros focos de condensación. Atelectasia subsegmentaria en el segmento basal posterior derecho secundaria a derrame pleural. Opacidad triangular en parénquima pulmonar del segmento apical de lóbulo superior derecho de 7 mm, sin cambios respecto tomografía previa (imagen 85). Pequeño nódulo pulmonar en el lóbulo superior izquierdo persiste sin cambios (imagen 131). Reservorio de quimioterapia en región pectoral izquierda con catéter venoso central subclavio izquierdo con extremo distal en vena cava superior.
IMPRESIÓN DIAGNÓSTICA: Examen negativo para tromboembolismo pulmonar. Nódulos pulmonares sin cambios de tamaño respecto estudio previo. Leve hidroneumotórax a derecha. Cambios postquirúrgicos con resección parcial del segundo y tercer arco costal derecho, extenso enfisema de partes blandas, resección parcial del lóbulo superior derecho y pequeño foco hemorragia - contusión pulmonar asociado.